Tomografía computada de tórax
Hallazgos: Árbol traqueo-bronquial principal permeable. Múltiples imágenes nodulares sólidas en ambos campos pulmonares, las mayores de 7,6 m en segmento anterior de lóbulo inferior derecho, de 7,3 mm en segmento medial de lóbulo medio y de 7 mm en segmento superior de la língula (imagen 196, 177, 145) No se observa focos de condensación. No se observa derrame pleural ni pericárdico. Corazón de tamaño normal. Como variante anatómica se identifica arco aórtico bovino. Linfonodo laterocavo de 5 mm. No se observan otros linfonodos mediastínicos aumentados de tamaño. Espondilosis multisegmentaria dorsal. No se observan lesiones óseas destructivas en esqueleto torácico.
Impresión: Múltiples nódulos pulmonares bilaterales compatibles con implantes secundarios.